TC de tórax
Hallazgos: Aorta torácica permeable, con extensas calcificaciones parietales difusas. No identifico hematomas intramurales ni flap de disección. Dilatación difusa y tortuosidad de la aorta descendente, con dos zonas de aumento de calibre a nivel torácico distal y abdominal proximal prerrenal, que miden 34 mm. La raíz aórtica mide: · Plano valvular: 25 mm · Segmento sinusal: 36 mm. · Unión sinotubular: 29 mm. · Aorta ascendente: 32 mm. Árbol tráqueo-bronquial permeable, de calibre conservado. Patrón reticular difuso, de predominio periférico y basal asociado a bronquiectasias por tracción y zonas de vidrio esmerilado. No se observa panalización. Enfisema centrolobulillar de predominio en lóbulos superiores. No identifico focos de condensación ni nódulos pulmonares sospechosos. Superficies pleurales lisas, sin derrame. Corazón aumentado de tamaño, con crecimiento del ventrículo izquierdo. Calcificaciones en arterias coronarias. Pericardio sin alteraciones. Clips quirúrgicos de revascularización. Puentes coronarios permeables. Se observa dos linfonodos paratraqueales inferiores, que miden hasta 11 mm. Alambres de cerclaje continuos e indemnes.
Impresión diagnóstica: Enfermedad pulmonar intersticial difusa con elementos de fibrosis, con patrón de probable UIP, asociado a enfisema pulmonar. Aneurismas de aorta descendente torácica y abdominal proximal. Cardiomegalia con crecimiento del VI. Ateroesclerosis de aorta y arterias coronarias.